Descripción de hallazgos:
Árbol tráqueo-bronquial principal permeable. Pulmones bien insuflados, sin imágenes de condensación. Nódulos de 2 mm en el segmento anterior del LSD y basal lateral del LII, sin cambios respecto a examen previo. Nódulos poligonales y paracisurales de hasta 7 mm en el lóbulo medio y segmento basal anterior del LID, sin cambios respecto a examen previo. No se observa derrame pleural. Corazón de tamaño normal. Grandes vasos mediastínicos de trayecto y calibre normales. Reservorio de quimioterapia con catéter yugular derecho con su extremo en vena cava superior. No se observan linfonodos mediastínicos aumentados de tamaño. Esqueleto torácico sin alteraciones significativas.

Impresión:
Nódulos pulmonares de naturaleza indeterminada, estables respecto a control previo.